TOMOGRAFÍA COMPUTADA DE TÓRAX

HALLAZGOS:
Pequeños nódulos pulmonares sólidos bilaterales. Pulmón izquierdo Nódulo de 6 mm en el lóbulo inferior izquierdo (imagen 133). Nódulo de 3 mm en lóbulo inferior izquierdo (imagen 171). Nódulo de 3 mm en el lóbulo inferior izquierdo (imagen 111). Nódulo de 4 mm en el lóbulo superior derecho (imagen 251). Pulmón derecho. Nódulo de 2 mm en el lóbulo superior derecho de 26 imagen 78) Nódulo de 3 mm en el lóbulo inferior derecho (imagen 122). Tráquea y bronquios principal permeables. Estructuras vasculares mediastínicas de trayecto y calibre normales. No se observa linfonodos mediastínicos aumentados de tamaño. Corazón de tamaño normal. Pericardio fino. Escasas placas calcificadas en las paredes aórticas.

IMPRESIÓN:
Pequeños nódulos pulmonares bilaterales de naturaleza indeterminada. Ateromatosis aórtica.